TC de tórax

Descripción de hallazgos:
Árbol traqueo-bronquial principal permeable. No se observa imágenes de condensación ni nódulos sospechosos. pequeños nódulos calcificados bilaterales, benignos. Signos de enfermedad pulmonar difusa caracterizado por engrosamiento intersticial intra y perilobulillar con distribución de predominio periférico, mayor hacia las bases, asociado a bronquiectasias y bronquiolectasias por tracción y vidrio esmerilado en las mismas regiones. No se observa panal. Superficies pleurales y pericardio sin alteraciones. Corazón de tamaño normal. Grandes vasos mediastínicos de trayecto y calibre normales. Ateromatosis cálcica aórtica. Calcificaciones en arterias coronarias. Linfonodos mediastínicos paratraqueales inferiores y subaórticos de hasta 10 mm. Esqueleto torácico sin lesiones traumáticas ni destructivas. Pequeña hernia hiatal por deslizamiento. Nódulo hipodenso exofítico renal derecho de 25 mm, posiblemente quiste.

Impresión diagnóstica:
Signos de enfermedad pulmonar intersticial, con elementos de fibrosis, con patrón de posible UIP. Ateromatosis aortocoronaria. Pequeña hernia hiatal.